Descripción de hallazgos:
Tráquea y bronquios de calibre normal, permeables. Múltiples nódulos pulmonares bilaterales (al menos 6), con halo en vidrio esmerilado de hasta 12 mm el mayor (imagen 121). Bandas atelectásicas gruesas en ambos lóbulos inferiores. No se identifican áreas de condensación ni derrame pleural. Corazón de tamaño normal. Arteria pulmonar de calibre conservado. Aorta calibre y trayecto normales. Vena cava superior con catéter venoso en vena cava superior. Linfonodos hiliares y mediastínicos normales. No se identifican lesiones óseas.

Impresión:
Nódulos pulmonares bilaterales de aspecto inflamatorio, que probablemente correspondan a aspergilosis pulmonar angioinvasiva. Atelectasias en ambos lóbulos inferiores.